Tomografía computada de tórax

Hallazgos:
Árbol traqueobronquial permeable. Leve dilatación distal de estructuras vasculares periféricas en lóbulos inferiores, que contactan con la superficie pleural. Algunas bronquiectasias por tracción en el segmento basal medial del lóbulo inferior derecho asociadas a fenomenos de fibrosis periosteofitos. Superficies pleurales y pericardio sin alteraciones. Tronco pulmonar de calibre en límite normal. Aorta de calibre conservado. Placas ateromatosas en arco aórtico y aorta descendente. Leve dilatación de arterias bronquiales. Corazón de tamaño conservado. No se observan informados mediastínicos aumentados de tamaño. No se observan lesiones óseas destructivas en el esqueleto torácico. Espondilosis dorsal.

Impresión diagnóstica:
Leve dilatación distal de estructura vasculares y tenues opacidades a nivel esmerilado que pueden estar en contexto de síndrome hepatopulmonar.